TC de tórax
Descripción de hallazgos: Tráquea y bronquios permeables, de calibre conservado. No se observan focos de condensación. Pequeño nódulo de 3 mm. en el ápice del hemitórax izquierdo y opacidad nodular también de 3 mm. en el segmento lateral del lóbulo medio. Granuloma calcificado en el lóbulo medio y pequeños granulomas peribronquiales en el lóbulo inferior izquierdo. No se observan focos de condensación. Tenue vidrio esmerilado y retículo periférico inespecífico. Superficies pleurales normales. Bandas parenquimatosas de aspecto residual en la língula. Aumento de calibre del tronco de la arteria pulmonar, mide 33 mm. Placas de calcio en la pared aórtica. Corazón de tamaño normal. No se observan adenopatías hiliares o mediastínicas. No se observan adenopatías cervicales inferiores. Cambios degenerativos de columna dorsal.
Impresión diagnóstica: Pequeños nódulos pulmonares de naturaleza indeterminada, con mayor probabilidad de un hallazgo benigno. Aumento de calibre del tronco de la arteria pulmonar.